Informe de TC de tórax
Descripción de hallazgos: Árbol traqueo bronquial principal permeable. Nódulos (4) sólidos de hasta 5 mm en lóbulo medio y segmento anterior del lóbulo superior derecho (imágenes 60, 61, 78 y 86), que no muestran variaciones de más de 1 mm respecto a estudio previo. Opacidades reticulares apicales izquierdas, asociadas a vidrio esmerilado, disminución de volumen y bronquiolectasias por tracción, compatibles con cambios post actínicos. Opacidades en vidrio esmerilado subpleurales derechas, que disminuyen en forma significativa en los cortes en prono. Superficies pleurales y pericardio sin alteraciones. Grandes vasos mediastínicos de trayecto normales. Ateromatosis del origen de la arteria subclavia izquierda, con estenosis de alrededor de un 50%, no evidente en examen previo. Corazón de tamaño normal. No se observan linfonodos mediastínicos aumentados de tamaño. Esqueleto torácico sin lesiones traumáticas ni destructivas. Cambios post quirúrgicos en pared torácica anterior izquierda.
Impresión: Cambios post actínicos apicales izquierdos. Nódulos (4) en lóbulo medio y lóbulo superior derecho, indeterminados, estables en tamaño. Estenosis del origen de la subclavia izquierda.